Tomografía computada de tórax
Hallazgos: Vía aérea principal permeable. Cambios postquirúrgicos de segmentectomía superior del LID. Persiste el leve derrame pleural derecho adyacente al lecho quirúrgico y el engrosamiento pleural nodular, sin cambios significativos. No se observa focos de condensación. Atelectasias subsegmentarias en los lóbulos superior e inferior derechos. Persiste de similar tamaño el pequeño nódulo pulmonar sólido del segmento apical derecho de 5 mm (imagen 50). No han aparecido nuevos nódulos sospechosos. Opacidades en vidrio esmerilado bilateral, más acentuado en lóbulo superior derecho, posiblemente en contexto de cambios postquirúrgicos. Corazón de tamaño normal. No se observa derrame pericárdico. Grandes vasos mediastínicos de trayecto y calibre conservado. Linfonodos mediastínicos e hiliares menores de 10 mm. Espondilosis dorsal multisegmentaria. No se observan lesiones destructivas en el esqueleto torácico. Bocio difuso con nódulos tiroideos hipodensos bilaterales.
Impresión: Control de cáncer pulmonar. Cambios postquirúrgicos en el lóbulo inferior derecho con derrame engrosamiento pleural, estable. Pequeño nódulo pulmonar apical derecho sin cambios. Bocio multinodular.